Descripción de hallazgos: Tráquea y bronquios permeables, de calibre normal. Enfisema centrolobulillar y paraseptal mayor en los lóbulos superiores. Opacidades de aspecto atelectásico basal posterior bilateral. Masa de aspecto neoplásico en el segmento apical del lóbulo superior derecho que contacta con el mediastino, mide 4.8 x 2.7 x 2.9 cm de diámetro, lobulado, sin evidente invasión del mediastino. Su extremo superior alcanza hasta la altura de los troncos supraaórticos y extremo inferior hasta la altura de la vena ácigos. Linfonodos mediastínicos de tamaño normal, excepto el linfonodo de la ventana aorto pulmonar que mide 13 mm de diámetro menor. Impresiona existir una adenopatía hiliar derecha que se confunde con la masa descrita. Opacidad nodular en vidrio esmerilado de 5 mm en el lóbulo medio. La aorta ascendente mide 35 mm y la aorta descendente 30 mm. El tronco de la arteria pulmonar mide 26 mm. Placas de ateroma en la pared aórtica. Corazón de tamaño normal. Dilatación de arterias bronquiales. No se observan lesiones óseas.
Impresión diagnóstica: Masa pulmonar en el lóbulo superior derecho de aspecto neoplásico. Adenopatías hiliar y mediastínica. Moderado enfisema pulmonar.